HALLAZGOS:
Artefacto de movimiento que limita la sensibilidad del estudio. Examen técnicamente adecuado, con buena opacificación de la arteria pulmonar y sus ramas. No se observan defectos de llene en el árbol arterial pulmonar compatibles con trombos. Tronco de la arteria pulmonar de 22 mm de diámetro. Cámaras cardiacas de tamaño conservado, con relación VD/VI < 1. Aorta torácica de diámetro conservado, con placas de ateroma calcificadas en su pared. Signos de trombosis crónica de la vena yugular interna derecha. Resto de grandes vasos mediastínicos sin alteraciones. Linfonodos paraesofágicos de hasta 8 mm. Superficies pleurales y pericardio sin alteraciones. Árbol traqueo-bronquial principal permeable. Pulmones adecuadamente insuflados, sin imágenes de condensación ni nódulos. Esqueleto torácico sin lesiones. Sonda cruzando esófago con extremo distal en estómago. Reservorio de quimoterapia en pared torácica derecha, con extremo del catéter en unión de vana subclavia izquierda con cava superior. Linfonodo axilar derecho aumentado de tamaño, mide 14 mm.

IMPRESIÓN:
Examen sin evidencias de tromboembolismo pulmonar. Linfonodos paraesofágicos y axilares aumentados de tamaño. Ateromatosis aórtica.